Tomografía computada de tórax
Hallazgos: Vía aérea principal permeable. Enfisema pulmonar paraseptal leve. No se observa focos de condensación ni nódulos pulmonares de carácter sospechoso. Sólo persiste discreto engrosamiento septal liso periférico, mayor en los lóbulos superiores y tenue vidrio esmerilado apical bilateral y subpleural bibasal, posiblemente residuales. No se identifica derrame pleural. Glándula tiroides levemente aumentada de tamaño. Grandes vasos mediastínicos de calibre normal, calcificaciones parietales aórticas. Corazón de tamaño normal, no se observa derrame pericárdico. No se identificaron adenopatías. Sin lesiones óseas de carácter agresivo. Cálculos calcificados en el lumen vesicular.
Impresión: Resolución de los focos de condensación y de las adenopatías mediastínicas. Enfisema pulmonar. Ateromatosis aórtica. Bocio difuso. Colelitiasis.